Informe de TC de tórax

Hallazgos:
Arbol tráqueo bronquial principal permeable. Opacidades lineales y reticulares de distribución difusa, tanto peribronquio-vascular como periférica, asociado a bronquiolectasias por tracción. No presenta panal. Nódulos sólidos pulmonares al menos 8 , bilaterales , el mayor de 7 mm LID (imagen 60).Dos nódulos calcificados el mayor de 7.5 mm en el segmento basal posterior izquierdo Se observa derrame pleural leve bilateral mayor a derecha, de densidad liquida no asociado a engrosamiento pleural Grandes vasos mediastínicos trayecto normal. Aorta ascendente mide 36 mm., ascendente 28 mm. y el tronco de la arteria pulmonar dilatado mide 29 mm. Ateromatosis calcica aortica y arterias coronarias Corazón de tamaño conservado. Pequeña calcificación de válvula aórtica Linfonodos paratraqueal inferior aumentado de tamaño mide 11 mm. Algunos linfonodos subcarinales e hiliares derechos calcificados Se observa acuñamiento anterior de T8. Higado disminuido de tamaño , de parénquima heterogéneo , bordes nodulares. Lesión nodular calcificada en segmento VIII , de 5 mm Bazo aumentado de tamaño mide 14 mm En la glándula suprarrenal derecha se observa una imagen nodular de 19 mm , sin cambios

Impresión:
Fibrosis pulmonar de patrón de posible UIP. Nódulos pulmonares pequeños de naturaleza indeterminada. Derrame pleural leve bilateral. Ateromatosis calcica aortica y arterias coronarias Signos de daño hepatico crónico con signos de hipertensión portal.